TC de tórax
Hallazgos: Tráquea y bronquios principales permeables. Focos de vidrio esmerilado mejor definidos y de mayor magnitud en lóbulo superior derecho. Han aparecido focos de vidrio esmerilado en lóbulo medio y segmento superior del lóbulo inferior derecho, que pudieran ser de origen inflamatorio. Atelectasia de lóbulo inferior izquierdo estable y aumento de las atelectasias de lóbulos superiores y lóbulo inferior derecho. Ha aumentado de derrame pleural izquierdo y ha aparecido mínimo derrame pleural derecho. No se observa neumotórax. El resto del estudio no muestra cambios significativos.